HALLAZGOS:
Tráquea y bronquios centrales permeables. En el parénquima pulmonar no observo nódulos sospechosos, persiste un nódulo paracisural izquierdo de 3 mm, que no ha variado. Nódulo calcificado paracisural derecho, sin variación. En el mediastino no hay evidencias de adenopatías, la aorta y la arteria pulmonar son de calibre normal. Corazón de tamaño conservado. No hay adenopatías hiliares ni supraclaviculares.

IMPRESIÓN:
Sin evidencias de diseminación torácica de primario conocido, diminuto nódulo paracisural estable.